Informe de TC de tórax
Hallazgos: Opacificación apropiada de la arteria pulmonar y sus ramas. No se observan defectos de llenado en la circulación arterial pulmonar compatibles con trombos. Tronco de la arteria pulmonar de calibre normal, mide 27 mm de diámetro. Restantes grandes vasos mediastínicos permeables y de calibre normal. Ateromatosis aortocoronaria y supraórtica, sin cambios. Cámaras cardiacas de tamaño conservado, con relación VD/VI < 1. Árbol traqueo-bronquial principal permeable, con algunas secreciones traqueales y bronquiales derechas, no obstructivas. Pulmones hipoinsuflados. Engrosamiento difuso bronquial bilateral que afecta a todos los lóbulos, asociado a engrosamiento de septos interlobulillares de contorno liso y bien delimitado, mayor en el pulmón derecho. Aumento de tamaño de masa pulmonar conocida de los segmentos apical y posterior del lóbulo superior derecho, que ahora mide aproximadamente 72 x 60 x 56 mm, la cual oblitera bronquios y arterias para dichos segmentos.. Se han agregado focos de condensación periféricos y algunos peribroncovasculares con predominio de lóbulos inferiores. Persisten los nódulos pulmonares bilaterales, algunos de ellos de mayor tamaño y otros que se relacionan con los focos de condensación descritos. Aumento atenuación en vidrio esmerilado en el lóbulo medio, língula y segmento basal anteromedial izquierdo, que pueden corresponder a zonas de sangramiento pulmonar. Enfisema pulmonar paraseptal y centrolobulillar estable Derrame pleural derecho de leve cuantía y derrame laminar izquierdo. No se observa neumotórax. Adenopatías mediastínicas, supraclaviculares, paracardíaca derecha e hiliares bilaterales de similar tamaño. Bocio difuso. Lesión osteolítica del cuerpo posterior y pedículo izquierdo de T9 de leve mayor tamaño, en este estudio comprometiendo la cortical del canal raquídeo. También de mayor tamaño la lesión del quinto arco costal derecho. En situación adyacente se observa rasgo de fractura reciente de sexto arco costal.
Impresión: Examen sin evidencias de tromboembolismo pulmonar. Aumento de tamaño de la masa pulmonar superior derecha y de los nódulos pulmonares. Focos de condensación bilaterales y signos de linfangitis carcinomatosa. Algunos focos de vidrio esmerilado que sugieren un sangramiento de las lesiones neoplásicas. Derrame pleural bilateral leve, mayor a derecha. Metástasis óseas.